Tomografía computada de tórax
Descripción de hallazgos: Tráquea y bronquios principales permeables. Pulmones poco insuflados. Bandas atelectásicas y opacidades subpleurales bilaterales por hipoventilación. Nódulo pulmonar sólido de 7 mm, con un bronquio en su interior, ubicado en el segmento basal medial del lóbulo inferior derecho (imagen 176), y otro nódulo solido de 6 mm ubicado en el segmento basal lateral del lóbulo inferior izquierdo (imagen 173). Opacidad redondeada, de base pleural, en el segmento lingular inferior, que mide aproximadamente 23 mm. Corazón de tamaño normal, no se observa derrame pericárdico. Calcificaciones severas en arterias coronarias izquierda y derecha. Grandes vasos mediastínicos de trayectos y calibres normales, en particular la arteria pulmonar mide 25 mm de diámetro. No hay calcificación significativa de la aorta ascendente. No hay contacto directo de estructuras cardíacas o grandes vasos con la tabla interna del esternón. No se observan linfonodos mediastínicos aumentados de tamaño. Esqueleto torácico sin lesiones traumáticas ni infiltrativas evidentes.
Impresión: Nódulos pulmonares y opacidad pulmonar periférica lingular, en el contexto pueden corresponder a émbolos sépticos, se sugiere controlar. Ateromatosis coronaria.